TC DE TÓRAX

DESCRIPCIÓN DE HALLAZGOS:
Arbol traqueobronquial principal permeable. Grandes vasos mediastínicos de trayecto y calibre normal. Defecto de llene central de la vena yugular izquierda, la cual no se extiende hacia el tronco braquiocefálico. Pulmones adecuadamente insuflados sin imágenes de condensación ni nódulos. No se observan linfonodos mediastínicos aumentados de tamaño. Adenopatía axilar izquierda de 17 mm sin cambios respecto a examen previo. No se observa derrame pleural ni neumotórax. Corazón de tamaño normal. No se observa derrame pericárdico.

IMPRESIÓN DIAGNÓSTICA:
Examen sin evidencias de diseminación intratorácica. La imagen descrita a nivel de la vena yugular izquierda puede corresponder a una trombosis parcial. Puede ser mejor evaluado con ecografía Doppler. Adenopatía axilar izquierda sin cambios respecto a examen previo.